Tomografía computada de tórax
Antecedentes: Hipertensión pulmonar en estudio.
Descripción de hallazgos: En el territorio vascular pulmonar no se observan defectos de llene que sugieran tromboembolismo. El tronco de arteria pulmonar mide 29 mm. Corazón de tamaño normal. La relación VD - VI es menor de 1. Aorta torácica de trayecto y calibre conservado. La aorta ascendente mide 26 mm y la aorta descendente 22 mm. La relación arteria pulmonar / aorta es mayor de 1. No se observan linfonodos hiliares o mediastínicos aumentados de tamaño. No se observa dilatación de arterias bronquiales. No se observan hallazgos sugerentes de shunt. Tráquea y bronquios de permeables, de calibre conservado. No se observan focos de condensación ni nódulos sospechosos. Arterias segmentarias de calibre conservado Opacidades hipoventilatorias posteriores bilaterales. No se observan lesiones óseas.
Impresión: Examen sin hallazgos sugerentes tromboembolismo pulmonar o un shunt. Aumento de calibre del tronco de la arteria pulmonar.